Tomografía computada de tórax

Hallazgos:
Examen técnicamente adecuado, con buena opacificación de la arteria pulmonar y sus ramas. No se observan defectos de llene en el árbol arterial pulmonar compatibles con trombos. Tronco de la arteria pulmonar de 30 mm de diámetro. Cámaras cardiacas de tamaño conservado, con relación VD/VI < 1. Calcificaciones en el plano valvular aórtico y mitral. Ateromatosis cálcica aórtica y de arterias coronarias. Adenopatías paratraqueales superiores derechas de hasta 16 mm y subcarinales de hasta 20 mm. No se observa derrame pericárdico. Leve derrame pleural bilateral. Árbol traqueo-bronquial principal permeable. Áreas de densidad en vidrio esmerilado bilaterales, de predominio peribroncovascular, asociadas a opacidades acinares de similar distribución y engrosamiento de septos interlobulillares, hallazgos que pueden presentarse en el contexto de congestión vascular pulmonar. Pequeñas imágenes quísticas aisladas en ambos lóbulos inferiores.

Impresión:
Examen sin evidencias de tromboembolismo pulmonar. Signos de congestión vascular pulmonar. Leve derrame pleural bilateral. Ateromatosis cálcica aórtica y de arterias coronarias. Adenopatías paratraqueales superiores derechas y subcarinales, inespecíficas.